Descripción de hallazgos: Examen técnicamente adecuado, con buena opacificación de la arteria pulmonar y sus ramas. No se observan defectos de llene en la arteria pulmonar y sus ramas compatibles con trombos. Aumento del compromiso pulmonar bilateral, con mayor extensión de las opacidades y progresión de algunas áreas de vidrio esmerilado a focos de condensación. Se aprecia, además, aparición de signos de organización y de leve engrosamiento septal apical bilateral, mayor a derecha. No se identifica derrame pleural. Corazón de tamaño normal, con relación VD/VI < 1. No se observa derrame pericárdico. Leve dilatación del tronco de la arteria pulmonar, mide 33 mm. Restantes grandes vasos mediastínicos de calibre normal. Adenopatías hiliar derecha de 11 mm y subcarinal de 16 mm. No se identifican lesiones óseas traumáticas ni destructivas.
Impresión diagnóstica: Examen sin evidencia de tromboembolismo pulmonar. Progresión del compromiso pulmonar, con mayor extensión y densidad de las opacidades bilaterales, y aparición de signos de organización. Leve dilatación del tronco de la arteria pulmonar, inespecífico. Adenopatías mediastínica e hiliar derecha. Resto del estudio sin cambios significativos.